Descripción de hallazgos: Se logra adecuado contraste a nivel de arteria pulmonar y ramas segmentarias. No se observan defectos de llene sugerentes de trombos. Arteria pulmonar a nivel de la bifurcación de calibre normal, mide 21 mm. Medidas de aorta torácica: - Anillo: 23 mm - Senos: 35 mm - Union sinotubular: 28 mm - Aorta ascendente: 36 mm - Aorta descendente: 25 mm No se observan flap de disección ni hematomas intramurales. Cámaras cardiacas de tamaño normal, sin desviación de septo y con relación VD/VI menor a 1. Árbol tráqueo-bronquial principal permeable. Grandes vasos mediastínicos de trayecto y calibre normal. Pulmones bien insuflados, sin imágenes de condensación. Quiste de 10 mm en el lóbulo inferior izquierdo. No se observa derrame pleural. No se observa linfonodos mediastínicos aumentados de tamaño.
Impresión diagnóstica: Examen sin evidencia de dilatación aneurismatica de la aorta torácica. .